Informe de TC de tórax
Descripción de hallazgos: Árbol traqueo-bronquial principal permeable. Pulmones adecuadamente insuflados. Opacidades en vidrio esmerilado en el segmento posterior del lóbulo superior derecho y ambos lòbulos inferiores. Pericardio sin alteraciones. No se observa neumotórax. Corazón de tamaño normal. Grandes vasos mediastínicos de trayecto y calibre normales. No se observan linfonodos mediastínicos aumentados de tamaño. Perdigones adyacentes al tercer, cuarto, octavo y noveno arcos costales posteriores izquierdos, que determinan artefacto metálico, sin visualizarse rasgos de fractura evidentes. Enfisema subcutáneo en relación a su trayecto.
Impresión: Focos en vidrio esmerilado con aspecto de pequeñas hemorragias intrapulmonares.